Informe de TC de tórax
Hallazgos: Vía aérea principal permeable. No se observa focos de condensación. Opacidad nodular alargada parcialmente calcificada en la língula de aproximadamente 7 mm. Pequeño nódulo de 2 mm en el segmento posterior de lóbulo superior derecho (imagen 65). No se observa derrame pleural. Grandes vasos mediastínicos de calibre conservado. Corazón de tamaño normal. Linfonodos mediastínicos de tamaño normal. Pequeño nódulo hipodenso tiroideo derecho de 5 mm. Esqueleto torácico sin lesiones destructivas.
Impresión diagnóstica: Pequeño nódulo pulmonar derecho de naturaleza indeterminada. Opacidad pulmonar focal izquierdas de aspecto no agresivo.